TC de tórax

Hallazgos:
Vía aérea principal permeable. Enfisema pulmonar paraseptal y centrolobulillar moderado a severo. Compromiso intersticial pulmonar bilateral caracterizado por bronquiolectasias por tracción, vidrio esmerilado y retículo de predominio periférico y mayor hacia las bases, sin cambios significativos respecto a previo. No se identifica nódulos sospechosos. No se observa derrame pleural. Grandes vasos de calibre conservado, el tronco arterial pulmonar mide 29 mm. Calcificaciones parietales aórticas y en el origen de los troncos supraaórticos. Aumento de tamaño del VI. No se observa derrame pericárdico. Extensas calcificaciones en arterias coronarias y stent en arterias DA y rama intermedia. Ateromatosis cálcica aortica. Linfonodos mediastínicos prevasculares, paratraqueales superiores e inferiores bilaterales y subcarinales aumentados de tamaño hasta 17 mm. Pequeña hernia hiatal por deslizamiento. Esqueleto torácico sin lesiones infiltrativas. Cálculos calcificados en el lumen vesicular. Calcificaciones vasculares renales bilaterales.

Impresión:
Enfermedad pulmonar difusa de aspecto cronico con patrón mixo dado por extenso enfisema y enfermedad pulmonar cpn patrón tipo UIP , sin cambios significativos. Dilatación ventricular izquierda, estable. Ateromatosis aortocoronaria. Adenopatías mediastínicas de probable origen reactivo, sin cambios. Pequeña hernia hiatal por deslizamiento. Colelitiasis.